Descripción de hallazgos:
Tubo traqueal bien posicionado. Parénquima pulmonar poco insuflados, presenta numerosos nódulos sólidos bilaterales, los de mayor tamaño en la língula y lóbulo inferior derecho, alcanzan 24 mm. Arteria pulmonar dilatada hasta 34 mm, ramas principales intrapulmonares permeables sin evidencia de tromboembolismo. Silueta cardíaca aumentada de tamaño. Parénquima pulmonar poco insuflado, presentando atelectasia pasiva y condensación de ambos lóbulos inferiores. Derrame pleural bilateral de leve cuantía. Sonda enteral por esófago torácico con extremo distal dirigido hacia estómago. Vía venosa izquierda con extremo en vena cava superior.

Impresión diagnóstica:
Examen negativo para tromboembolismo pulmonar. Condensación atelectásica en ambas bases pulmonares asociado a derrame. Enfermedad neoplásica diseminada con múltiples nódulos de aspecto metastásico pulmonares. Signos de hipertensión pulmonar.